TC DE TÓRAX
HALLAZGOS: Árbol traqueo-bronquial principal permeable. Engrosamiento de paredes bronquiales especialmente en el lóbulo superior derecho y pequeñas imágenes nodulares en la pared posterior de los bronquios fuentes, posiblemente secreciones. En el segmento apical y, en menor medida, en el segmento posterior del lóbulo superior derecho se observa una masa redondeada sólida con realce heterogéneo, de bordes espiculados, que produce tracción del parénquima y de la pleura adyacente, se asocia a leve engrosamiento septal y amputa las estructuras broncovasculares subsegmentarias comprometidas, tiene una calcificación puntiforme y mide 45 x 40 mm en sus mayores dimensiones en el plano axial. Por otra parte, se observa área subsólida mixta el segmento posterior del lóbulo superior derecho, adyacente a la masa antes descrita y al hilio, mide 41 mm en su eje mayor en el plano axial (imagen 100). Pequeños nódulos de hasta 4 mm en el segmento apical del LSD (imagen 48), segmento posterior del lóbulo superior derecho (imagen 110), segmento apical de lóbulo inferior derecho (imagen 148). Leve enfisema pulmonar de predominio paraseptal. Tenues densidades micronodulares centrolobulillares en vidrio esmerilado en lóbulos superiores, con aspecto de bronquiolitis respiratoria en relación con hábito tabáquico. No se observa derrame pleural. Adenopatías hiliares derechas de hasta 12 mm. No se identifica linfonodos mediastínicos mayores de 10 mm. Pericardio sin alteraciones. Corazón de tamaño normal. Calcificaciones coronarias. Leve dilatación y defectos de llene hipodensos en ramas de arteria pulmonar para los segmentos basal lateral del lóbulo inferior izquierdo y basales lateral y posterior del lóbulo inferior derecho compatibles con trombos, en este estudio no angiográfico. Grandes vasos mediastínicos de trayecto y calibre normales. Placas de ateroma blandas y calcificadas en aorta ascendente, arco aórtico, aorta descendente y origen de vasos supraaórticos. Esqueleto torácico sin lesiones infiltrativas evidentes. Secuelas de fracturas costales posteriores a izquierda. Quistes y calcificaciones renales bilaterales. Nódulo suprarrenal derecho sólido, mide 16 mm.
IMPRESIÓN: Masa pulmonar de aspecto neoplásico en el lóbulo superior derecho. Adenopatías hiliares derechas. Leve enfisema pulmonar. Tromboembolismo pulmonar segmentario bilateral, sin signos de sobrecarga ventricular derecha. Ateromatosis aortocoronaria. Nódulo sólido suprarrenal derecho.